Tomografía computada de tórax
Hallazgos: Árbol traqueo-bronquial permeable. No se observa imagen de condensación. Nódulo solido de 4 mm en el segmento lateral del lóbulo medio (imagen 169) Nódulo calcificado de 3 mm, benigno. (Imagen 82) Nódulo triangular de 4 mm en cisura menor compatible con linfonodo (Imagen 135) Atelectasia subsegmentaria basal izquierda. Leve enfisema centrolobulillar. Superficie pleural y pericardio sin alteraciones. Grandes vasos mediastínicos de calibre y trayecto normal. No se observa linfonodos mediastínicos ni axilares mayores de 10 mm. Esqueleto óseo sin lesiones traumáticas ni infiltraciones. Gran hernia hiatal por deslizamiento, con ascenso del fondo y parte del cuerpo gástrico al tórax. Discontinuidad de ambos hemidiafragma, mayor a izquierda compatible con hernia de Bochdalek. Adenopatías cervicales inferiores derechas asociadas a cambios de aspecto inflamatorio de las partes blandas adyacentes. No se observa colecciones líquidas. Nódulos calcificados en mama derecha.
Impresión: Adenopatías cervicales inferiores derechas y cambios inflamatorios de las partes blandas adyacentes asociados. Pequeño nódulo pulmonar derecho de etiología indeterminada. Gran hernia hiatal. Leve enfisema pulmonar.